TC de tórax
Descripción de hallazgos: Árbol tráqueo-bronquial principal permeable. Campos pulmonares sin imágenes de condensación. Pequeño nódulo calcificado de 2mm en el segmento posterior del lóbulo superior derecho. Grandes vasos mediastínicos de trayecto y calibre normal. Ateromatosis cálcica del arco aórtico y aorta descendente. No se observa linfonodos mediastínicos aumentados de tamaño. No se observa derrame pleural ni pericárdico. Corazón de tamaño normal. Espondilosis dorsal. No se identifican lesiones óseas destructivas en el esqueleto torácico.
Impresión diagnóstica: Examen sin evidencias de diseminación torácica. Ateromatosis cálcica aórtica.